Informe de TC de tórax

Descripción de hallazgos:
Árbol traqueo-bronquial principal permeable. Pulmones adecuadamente insuflados . Masa pulmonar de aspecto neoplásico en el segmento posterior de LSD que mide 37 x 31 x 45 mm en sus diámetros transverso, anteroposterior y craneocaudal respectivamente. Opacidades en vidrio esmerilado adyacente a la masa descrita. Nódulos de 5 mm en el segmento superior de LID ( imagen 181) y en língula (imagen 203). Existen otros pequeños nódulos de base pleural bilaterales de hasta 4 mm. Leve a moderado derrame pleural derecho. No se identifica derrame pleural izquierdo. Pericardio sin alteraciones. Corazón de tamaño normal. Grandes vasos mediastínicos de trayecto y calibre normales. No se observan linfonodos mediastínicos aumentados de tamaño. Lesión de aspecto destructivo del arco posterior de la cuarta costilla derecha, adyacente a masa tumoral. Resto del esqueleto torácico sin lesiones traumáticas ni infiltrativas evidentes.

Impresión:
Masa pulmonar de aspecto neoplásico en LSD con compromiso destructivo por contigüidad del 4to arco costal posterior. Leve a moderado derrame pleural derecho. Nódulos pulmonares bilaterales según lo descrito.